Informe de TC de tórax
Hallazgos: Aneurisma de la aorta torácica ascendente y descendente. Respecto a estudio previo se observa prótesis en aorta ascendente en una extensión de 48mm, sin colecciones periprotésicas. Persiste trombo mural de hasta 17 mm de espesor en la aorta torácica descendente, sin cambios. Ateromatosis cálcica aortica. Tronco de la arteria pulmonar de 22mm de diámetro. Arteria pulmonar y sus ramas principales, hasta el nivel segmentario, presenta calibre normal, contornos regulares, sin evidencias de tromboembolismo. Corazón de tamaño normal. Linfonodos mediastínicos de tamaño normal. Leve derrame pericárdico asociado a pneumomediastino, probablemente post quirúrgicos. Derrame pleural bilateral, de densidad líquida (promedio 15UH), leve a derecha y moderado a izquierda. Atelectasias pasivas de segmentos dependientes de lóbulos inferiores, mayor a izquierda. Árbol traqueo-bronquial principal permeable. Esqueleto torácico sin lesiones.
Impresión diagnóstica: Aneurisma de la aorta torácica ascendente y descendente con trombo mural, sin signos de complicación. Prótesis de aorta ascendente. Respecto a estudio previo, ha aparecido derrame pericárdico y pneumomediastino, probablemente postquirúrgico. Derrame pleural bilateral, mayor a izquierda. Ateromatosis cálcica aórtica.